INFORME DE TC DE TÓRAX

HALLAZGOS:
Árbol traqueo-bronquial principal permeable. No se identifican focos de condensación ni nódulos de aspecto sospechoso. Atelectasias subsegmentaria en situación dependiente en lóbulos inferiores, probablemente por hipoventilación. Superficies pleurales y pericardio sin alteraciones. Corazón de tamaño normal. Grandes vasos mediastínicos de trayecto y calibre normal. No se observan linfonodos mayores de 10 mm. No se identifican lesiones óseas de aspecto agresivo. Pequeña hernia hiatal por deslizamiento.

IMPRESIÓN:
Atelectasis subsegmentarias bibasales. Resto del estudio sin hallazgos de significado patológico.